INFORME DE TC DE TÓRAX

HALLAZGOS:
Derrame pleural derecho de moderada cuantía con realce y engrosamiento de las hojas pleurale y una burbuja de gas en su espesor. Hacia su extremo superior presenta una distribución que sugiere loculación. . Bandas atelectásicas y pequeño foco de condensación periferico en segmentos basales del lóbulo inferior derecho. No se observa masa pulmonar. El árbol traqueo bronquial principal se observa permeable. En la región subcarinal se observa linfonodos discretamente aumentados de tamaño, posiblemente reactivos. El esófago se observa distendido. Sutura de anastomosis esófago enteral

IMPRESIÓN:
Derrame pleural derecho loculado. El realce y engrosamiento de la pleura y el gas en su espesor sugiere que se trate de un empiema. Pequeño foco de condensación periferico en el lóbulo inferior derecho. Puede corresponder a un foco neumónico o a atelectasia pasiva secundaria al derrame.